TC de tórax

Hallazgos:
Árbol traqueo-bronquial principal permeable. Escasas secreciones mucosas traqueales. En el segmento apicoposterior de lóbulo superior izquierdo se identifica una masa sólida, retráctil, de bordes espiculados, que mide 23 x 33 x 27 mm en sus diámetros transverso, anteroposterior y cefalocaudal respectivamente y asocia engrosamiento de los septos adyacentes. Quistes enfisematosos aislados. Superficies pleurales y pericardio sin alteraciones. Corazón de tamaño normal. Prótesis valvular aórtica. Grandes vasos mediastínicos de trayecto y calibre normales. Algunas placas ateromatosas calcificadas en aorta y troncos supraaórticos. Adenopatías mediastínicas de hasta 12 mm en la ventana aortopulmonar, paraaórtica e hiliares izquierdas. Pequeño nódulo de 5 mm en el lóbulo tiroideo izquierdo. Esqueleto torácico sin lesiones traumáticas ni destructivas evidentes. Moderados cambios degenerativos multisegmentarios. Lesión estirpe de lipomatosa no agresiva en relación a la musculatura paravertebral posterior izquierda de 65 mm de diámetro transverso máximo.

Impresión:
Masa en lóbulo superior izquierdo con aspecto de neoplasia primaria pulmonar. Adenopatías mediastínicas izquierdas. Prótesis valvular aórtica. Ateromatosis aórtica y de vasos supraaórticos. Pequeño nódulo tiroideo izquierdo.